INFORME DE TC DE TÓRAX
HALLAZGOS: Arteria pulmonar de calibre normal, permeable se alcanza adecuada opacificación de sus ramas no identificándose defectos endoluminales. Vaso supra aórtico de configuración habitual. Aorta de calibre conservado. Tubo endotraqueal en posicion adecuada. Bronquios principales permeables. Sonda nasoenteral con su extremo distal a nivel gástrico. No se observa linfonodos mediastínicos mayores a 10 mm. Corazón se observa aumentado de tamaño y la relación ventrículo derecho y ventrículo izquierdo es menor a 1. Pulmones se observan bien expandidos. Han aparecido focos de condensación en ambos lóbulos inferiores y algunas opacidades en vidrio esmerilado con patrón en mosaico asociado a reticulo intralobulillar y algunos .septos intralobulillares engorsados.
IMPRESIÓN: Examen negativo para TEP. Los hallazgos descritos a nivel de los campos pulmonares pueden estar en el contexto de un cuadro infeccioso